INFORME DE TC DE TÓRAX

HALLAZGOS:
Arbol traqueo bronquial principal permeable. En el parénquima pulmonar se demuestra múltiples nódulos de distintos tamaños, no calificados, bien delimitados de distribución al azar en ambos lóbulos pulmonares, los de mayor tamaño corresponden a un nódulo de 7.8 mm en el segmento anterior del lóbulo superior izquierdo. Nódulo de 6 mm en segmento anterior del lóbulo superior derecho. Nódulo de 5.5 mm en segmento lingular superior, con un nódulo alargado subpleural de 7 mm en segmento basal anterior de lóbulo inferior izquierdo, un nódulo de 6 mm en segmento basal lateral del lóbulo inferior derecho. No se observa derrame pleural. No hay signos de compromiso pulmonar intersticial. En el mediastino no se demuestra adenopatías. Aorta y arteria pulmonar son de calibre normal. No hay derrame pleural ni pericárdico.

IMPRESIÓN:
Múltiples nódulos pulmonares, de aspecto sugerente de implantes secundarios.